Descripción de hallazgos:
Solución de continuidad en hipocondrio derecho de los planos cutáneos y muscular, en relación al vientre superior del recto abdominal ispilateral, asociado a leve enfisema de partes blandas. No se observan colecciones adyacentes ni compromiso de la cavidad pleural o mediastino. Arbol tráqueo bronquial principal permeable. Enfisema paraseptal apical bilateral leve No se observan nódulos pulmonares ni imágenes de condensación. Pleura y pericardio sin alteraciones. Corazón de tamaño conservado. Grandes vasos mediastínicos de trayecto y calibre normal. El tronco de la arteria pulmonar mide 25 mm y la aorta ascendente mide 37 mm. No se observan linfonodos mayores a 10 mm. No se observan lesiones óseas destructivas ni traumáticas.

Impresión diagnóstica:
Solucionan de continuidad de las partes blandas en hipocondrio derecho según lo descrito Mínimo enfisema pulmonar.